TOMOGRAFÍA COMPUTADA DE TÓRAX

HALLAZGOS:
Vía aérea principal permeable. Leve engrosamiento de las paredes bronquiales. Opacidades de reticulares intralobulillares subpleurales asociadas a tenue vidrio esmerilado de predominio basal y segmentos anteriores de lóbulos superiores, y con bronquiolectasias por tracción, sin panalización. Y llama la atención el compromiso parcheado y peribroncovascular del compromiso intersticial, particularmente en la regiones basales. También a relativo respeto de los senos costofrénicos. En los cortes en espiración se observan zonas atrapamiento aéreo en al menos cuatro lóbulos. No se observan nódulos sospechosos. Leve enfisema centrolobulillar. Superficies pleurales y pericardio sin alteraciones. Corazón de tamaño normal. Calcificación del anillo valvular de la mitral. Aorta y tronco de la arteria pulmonar de calibre y trayectos normales. Placas de ateroma calcificado aórticas, arteria coronaria derecha. Adenopatía periesofágica inferior izquierda de 9 mm. Espondilosis de la columna dorsal. No se observan lesiones traumáticas ni destructivas evidentes.

IMPRESIÓN:
Enfermedad intersticial pulmonar con elementos de fibrosis, con signos de inconsistencia para UIP (patrón peribroncovascular y atrapamiento aéreo). Se sugiere considerar una alveolitis extrínseca en el diagnóstico diferencial. Leve enfisema pulmonar. Adenopatía periesofágica inespecífica. Ateromatosis de la aorta y arteria coronaria derecha.